TC DE TÓRAX
HALLAZGOS: Los nódulos pulmonares ubicados en el segmento superior del lóbulo inferior derecho y segmento lateral de este mismo lóbulo no presentan cambios al comparar con estudio anterior. Pequeño engrosamiento en el plano de la cisura menor, también sin variación. El nódulo del segmento posterior del lóbulo inferior izquierdo ya no se observa. No han aparecido otros nódulos. No se observan focos de consolidación pulmonar. Superficies pleurales normales. Corazón de tamaño normal. La aorta ascendente mide 33 mm y la aorta descendente 24 mm. La arteria pulmonar principal mide 24 mm. Linfonodos mediastínicos de tamaño normal.
IMPRESIÓN DIAGNÓSTICA: Nódulos pulmonares derechos sin cambios de morfología ni tamaño al comparar con estudio de Mayo del 2011. El nódulo del segmento posterior del lóbulo inferior izquierdo ya no se observa.